HALLAZGOS:
Arteria pulmonar y sus ramas principales se encuentran permeables, de calibre y trayecto conservados. Aorta ascendente, descendente y arco aórtico de trayecto y calibre normales, sin imágenes sugerentes de disección, hematomas ni cambios inflamatorios perivasculares. Orígenes de los troncos supraaórticos permeables. No se observa placas ateromatosas de aspecto vulnerable. Cavidades cardíacas de tamaño conservado, con relación VD/VI < 1. Árbol traqueo-bronquial principal permeable. No se identifica focos de condensación ni nódulos sospechosos. Superficie pleural y pericardio sin alteraciones. Linfonodos mediastínicos de tamaño conservado. No se aprecia lesiones óseas destructivas ni traumáticas.

IMPRESIÓN DIAGNÓSTICA:
Estudio sin hallazgos patológicos.